Informe de TC de tórax

Hallazgos:
Árbol tráqueo-bronquial principal permeable. Grandes vasos mediastínicos de trayecto y calibre normal. Placas ateromatosas calcificadas aórticas. Linfonodo mediastínico aorto pulmonar de 12 mm. Linfonodo mediastínico subcarinal de 18 mm Linfonodo mediastínico traqueobronquial izquierdo de 12 mm Linfonodo mediastínico paraaortico de 12 mm bajo la vena pulmonar inferior izquierda Linfonodos mediastínicos paraesofágicos inferiores de 10 y 8 mm. Linfonodos mediastínicos supradiafragmáticos derechos de 22 y 11 mm y supradiafragmático izquierdo de 11 mm. Focos de atenuación en vidrio esmerilado y pequeños focos de condensación lobulillares en el lobulo superior izquierdo. Derrame pleural laminar a izquierda. Corazón de tamaño normal.

Impresión diagnóstica:
Adenopatías mediastinicas. Derrame pleural izquierdo Las opacidades pulmonares del lobulo superior izquierdo posiblemente corresponden a fenómenos inflamatorios.